TC de tórax
Hallazgos: Vía aérea central principal permeable. No se identifica focos de condensación. Trazas de enfisema centroacinar y mínimo paraseptal en lóbulos superiores. Nódulos pulmonares sólidos en segmento apicoposterior del lóbulo superior izquierdo entre 3 y 7 mm (a modo de ejemplo imágenes 30, 34, 40, 55 y 99) y otros en lóbulo superior derecho de entre 2 y4 mm (ejemplos imágenes 63, 89, 91y 120). Dos opacidades nodulares de 3 mm en segmento lateral del lóbulo inferior izquierdo. (Imágenes 244 y 239) Moderado derrame pleural derecho, con densidad líquida y sin signos de loculación, que determina atelectasia casi total lobar inferior derecha. Atelectasia parcial de lóbulo medio y algunas bandas subsegmentarias bilaterales. Aorta torácica de calibre normal, con placas ateromatosas calcificadas en el arco y aorta descendente. Troncos vasculares supraaórticos también muestran placas calcificadas. Arteria pulmonar de calibre normal, mide 27 mm. Corazón de tamaño normal. Calcificaciones en vasos coronarios. Leve a moderado derrame pericárdico, con un espesor máximo de 17 mm. Adenopatías mediastínicas bilaterales prevasculares de hasta 17 mm, paratraqueales superiores e inferiores derechas de 18 mm, hiliar derecha de 12 mm y pequeñas retrocrurales derechas de 7 mm. También identifico adenopatías en cadenas mamarias interna izquierda con una de mayor tamaño que mide 12 mm. Adenopatías cervicales bajas bilaterales, algunas retropectorales derechas y axilares bilaterales de hasta 15 mm. Lesión ósea mixta, con componente lítico y esclerótico del cuerpo del esternón. No identifico otras lesiones evidentes en el esqueleto torácico. Glándula tiroides aumentada de tamaño, de aspecto heterogéneo y con algunos nódulos hipodensos.
Impresión diagnóstica: Nódulos pulmonares bilaterales, de naturaleza indeterminada. Múltiples adenopatías mediastínicas e hiliares, cervicales bajas, en cadena mamaria y axilares, de naturaleza indeterminada. Considerar compromiso secundario dado antecedentes. Lesión ósea mixta esternal indeterminada. También pudiera corresponder a una lesión secundaria. Trazas de enfisema pulmonar. Moderado derrame pericárdico. Moderado derrame pleural derecho y leve izquierdo, con atelectasia lobar inferior derecha. Ateromatosis aórtica, de vasos coronarios y troncos supraaórticos. Bocio multinodular.